TC de tórax
Hallazgos: Tráquea y bronquios principales permeables. Pulmones adecuadamente insuflados. No se observan focos de condensación. No se observa nodulos pulmonares sospechosos . Focos de retículo subpleural del segmento basal posterior del lóbulo inferior derecho, sin elementos de fibrosis, sin cambios. Superficies pleurales sin alteraciones. Corazón de tamaño normal. Pericardio fino. Grandes vasos mediastínicos de trayecto y calibre normal. Placas calcificadas del arco aórtico. No se observan linfonodos aumentados de tamaño. Esqueleto tóracico sin lesiones traumáticas ni destructivas. Cambios degenerativos de la columna dorsal.
Impresión: Estudio sin hallazgos sugerentes de diseminación torácica. Sin cambios significativos respecto a examen previo.